TOMOGRAFÍA COMPUTADA DE TÓRAX

DESCRIPCIÓN DE HALLAZGOS:
Árbol traqueo bronquial principal permeable. En el parénquima pulmonar persiste un compromiso difuso, caracterizado por micro nódulos de distribución peri linfáticas presentes en ambos lóbulos superiores y opacidades reticulares de distribución periférica, no se observa áreas de panalización y este compromiso difuso no ha variado con respecto a estudio previo. Pequeño nódulo no calcificado de forma triangular en el segmento superior de la língula, sin variación respecto a control previo. El linfonodo descrito en el hilio pulmonar izquierdo a disminuido levemente de tamaño alcanzando actualmente 10 mm. Persiste una dilatación leve de la aorta ascendente, que alcanza 4.3 cm, sin variación. Corazón de tamaño normal. No se observa derrame pericardico ni pleural.

IMPRESIÓN:
Pequeño nódulo pulmonar estable. Enfermedad pulmonar intersticial estable. Pequeño nódulo pulmonar sin variaciones respecto a control previo. Leve dilatación de la aorta ascendente, estable.